TC de tórax

Antecedentes clínicos de Obs nódulo pulmonar. Tos. Hallazgos. Tráquea y bronquios de calibre normal. Secreciones traqueobronquiales. Enfisema pulmonar paraseptal en ambos lóbulos superiores. Leve engrosamiento de las paredes bronquiales central bilaterales. Leve engrosamiento reticular del lóbulo inferior derecho adyacente a prominentes osteofitos vertebrales. Opacidad en vidrio esmerilado de 8 mm en el LSD. No hay evidencias de derrame pleural. Corazón de tamaño normal. Arteria pulmonar de calibre conservado. Aorta de calibre normal, levemente elongada, con placa ateroma calcificadas en el cayado. Leve ateromatosis cálcica en tronco braquiocefálico. No se identifican adenopatías mediastínicas ni axilares. Pared torácica conservada. No se identifican lesiones óseas. Cambios degenerativos de la columna dorsal.

Impresión:
Enfisema paraseptal en ambos lóbulos superiores. Leve engrosamiento las paredes bronquiales centrales y secreciones, probablemente inflamatorio. Pequeño nódulo en vidrio esmerilado del LSD.